Tomografía computada de tórax
Descripción de hallazgos: Arbol tráqueo bronquial principal permeable. Pulmones adecuadamente insuflados, sin imágenes de condensación. Pequeño nódulo pulmonar de 4 mm en el lóbulo superior derecho Superficies pleurales sin alteraciones. Corazón de tamaño normal. Gruesas calcificaciones en el anillo mitral. Leve cantidad de líquido pericárdico. Grandes vasos mediastínicos de trayecto normal. Aorta ascendente mide 36 mm., aorta descendente 28 mm y tronco de la arteria pulmonar 30 mm. Placas ateromatosas cálcicas aórticas, escasas en aorta ascendente y más numerosas en arco aórtico y aorta descendente. Aterosclerosis de troncos supraaórticos. Extensa ateromatosis de arterias coronarias. No se observan linfonodos mediastínicos aumentados de tamaño. Esqueleto torácico sin alteraciones.
Impresión diagnóstica: Extensa ateromatosis cálcica de aorta, vasos supraaórticos y arterias coronarias. Leve dilatación de arteria pulmonar.